Informe de TC de tórax
Hallazgos: Ascenso diafragmático derecho. Vía aérea principal permeable. Engrosamiento difuso de las paredes bronquiales. No se identifica focos de condensación. Nódulos pulmonares sólidos de 3 mm en el segmento anterior del lóbulo superior izquierdo (132) y en el segmento basal anterior del lóbulo inferior derecho (181). Trazas de enfisema pulmonar centrolobulillar. Grandes vasos mediastínicos de calibre conservado. Corazón de tamaño normal. Calcificaciones coronarias y en la pared de la aorta, destacando una placa calcificada en el arco que determina mínima dilatación parietal. No se observa derrame pleural ni pericárdico. Linfonodo paratraqueal inferior derecho de 14 mm. Sin lesiones óseas de carácter agresivo. Cambios postquirúrgicos de gastrectomía Gran hernia de la pared abdominal supraumbilical con contenido adiposo y asas intestinales, sin signos de complicación. Algunos divertículos de colon, no complicados.
Impresión: Ateromatosis aortocoronaria. Pequeños nódulos pulmonares de naturaleza indeterminada, se sugiere controlar en 12 meses. Adenopatía mediastínica derecha, inespecífica. Enfisema pulmonar.